TC de tórax
Hallazgos: Arbol tráqueo bronquial principal permeable. Grandes vasos mediastínicos de calibre y trayecto normales. Pulmones hipoinsuflados. Respecto con examen previo han desaparecido las opacidades en vidrio esmerilado del lóbulo superior derecho, persistiendo escasas densidades centrolobulillares en el segmento posterior del lóbulo inferior de ese lado. Bandas atelectásicas en lóbulo inferior derecho. Ascenso del hemidiafragma derecho. Leve derrame pleural izquierdo, cuya distribución sugiere loculación. No se identifica linfonodos mediastínicos aumentados de tamaño. Linfonodo calcificado en el arco aórtico. Corazón de tamaño normal. Dos catéteres venosos centrales, con extremos distales en vena cava superior y aurícula derecha. Masa suprarrenal izquierda con los caracteres de mielolipoma, previamente descrita.
Impresión: Bandas atelectásicas en lóbulo inferior derecho. Leve derrame pleural izquierdo loculado. Mielolipoma suprarrenal izquierdo.